Tomografía computada de tórax
Hallazgos: Árbol traqueobronquial principal permeable. Solución de continuidad del plano dermo-epidérmico de la región dorsal lateral derecha a la altura de T10-T11 con aumento de volumen y densidad de las partes blandas adyacentes, con extravasación del medio de contraste en fase venosa y enfisema del plano muscular vecino. A este nivel se identifica un fino trayecto lineal hiperdenso en el segmento basal posterior del LID, el cual en su trayecto presenta una imagen cistoídea ovalada de hasta 23 mm de longitud y tenues focos de vidrio esmerilado adyacentes. Leve hemoneumotórax derecho. Finas bandas atelectásicas subsegmentarias basales derechas. Superficie pleural izquierda sin alteraciones. No se observan nódulos pulmonares mayores de 5 mm. Corazón de tamaño normal. Pericardio sin alteraciones. Grandes vasos mediastínicos de calibre y trayecto conservado. Linfonodos mediastínicos e hiliares de tamaño conservado. Esqueleto torácico sin evidencia de lesión traumática ni infiltrativa.
Impresión diagnóstica: Leve hemoneumotórax derecho con una imagen sugerente de pequeña laceración pulmonar. Solución de continuidad del plano dermo-epidérmico de la región dorsal lateral derecha con extravasación del medio contraste en fase venosa y leve enfisema muscular adyacente.